Informe de TC de tórax
Hallazgos: Traquea y bronquios permeables y de calibre normal. Banda lineal atelectásica o bien residual en el segmento anterior del lóbulo superior. Granulomas calcificados en el lóbulo superior derecho. Pequeño nódulo no calcificado de 3 mm. en el segmento superior del lóbulo inferior izquierdo. Leve derrame pleural bilateral. La aorta ascendente mide 3,5 y la descendente 2,8 cm. medida a nivel del tronco de la arteria pulmonar. La aorta descendente y la arteria innominada presentan calcificaciones en su pared secundarias a ateromatosis. Aumento del diámetro del tronco de la arteria pulmonar que alcanza hasta 3,2 cm. y sugiere una hipertensión. Ateromatosis de arterias coronarias. Corazón de morfología conservada. Linfonodo paratraqueal derecho levemente aumentado de tamaño, de 10 mm.
Impresión diagnóstica: Pequeño nódulo pulmonar en el lóbulo inferior izquierdo de aspecto tomográfico indeterminado. Leve derrame pleural bilateral. Ateromatosis aórtica y de arterias coronarias.